TC de tórax
Hallazgos: Tráquea y bronquios principales permeables. Pulmones bien insuflados, sin imágenes de condensación. Nódulo de 2 mm (imagen 131) endobronquial con aspecto de impactación mucosa en segmento superior de la língula. No se observa nódulos sospechosos. Nódulo calcificado de 4 mm (imagen 123) en segmento superior de la língula, sin cambios. Superficies pleurales y pericardio sin alteraciones. Corazón de tamaño normal. Grandes vasos mediastínicos de trayecto y calibre normal. En mediastino anterior se identifica tejido tímico, el que no presenta cambios significativos respecto a estudio previo. No se observa tiroides. No se observa linfonodos mediastínicos mayores de 10 mm. No se observa lesiones óseas traumáticas ni destructivas. Lesión con densidad de partes blandas con calcificaciones nodulares en tejido subcutáneo paravertebral inferior izquierdo, sin cambios.
Impresión: Sin evidencias de diseminación secundaria.